TC de tórax

Descripción de hallazgos:
Examen limitado por artefacto de movimiento de la paciente. Examen técnicamente adecuado, con buena opacificación de la arteria pulmonar y sus ramas. No se observan defectos de llene en el árbol arterial pulmonar compatibles con trombos. Tronco de la arteria pulmonar de 29 mm de diámetro. Cámaras cardiacas de tamaño conservado, con relación VD/VI < 1. Grandes vasos mediastínicos sin alteraciones. Ateromatosis cálcica aórtica y coronaria. No se observan linfonodos mediastínicos aumentados de tamaño. Superficies pleurales y pericardio sin alteraciones. Árbol traqueo-bronquial principal permeable. Pulmones adecuadamente insuflados, sin imágenes de condensación. Atelectasia del lóbulo medio. Hernia hiatal por deslizamiento. Prótesis mamaria izquierda.

Impresión:
Examen limitado por artefacto de movimiento de la paciente. En estas condiciones sin evidencias de tromboembolismo pulmonar. Atelectasia del lóbulo medio.